TC de tórax
Hallazgos: Vía aérea principal permeable. No se observan focos de condensación. Dos pequeños nódulos pulmonares sólidos de 4 mm en el segmento apical del LSD (imagen 99) y basal lateral del LID (imagen 175), inespecíficos. Superficies pleurales y pericardio sin alteraciones. Corazón de tamaño normal. Grandes vasos mediastínicos de calibre y trayecto conservados. No se observan linfonodos mediastínicos aumentados de tamaño. Esqueleto torácico sin lesiones traumáticas o infiltrativas evidentes.
Impresión diagnóstica: Nódulos pulmonares derechos inespecíficos.